Tomografía computada de tórax
Descripción de hallazgos: Vía aérea principal permeable. Se ha retirado el tubo traqueal. Secreciones oclusivas en el bronquio intermedio y los bronquios segmentarios del lóbulo inferior izquierdo. Moderado derrame pleural bilateral, de similar cuantía. Atelectasia completa del lóbulo medio y de gran parte de los lóbulos inferiores. Aumento de calibre del tronco de la arteria pulmonar, mide 35 mm. Calcificaciones parietales aórticas y en los troncos supraaórticos. Catéter yugular derecho con extremo distal en vena cava superior. Corazón de tamaño normal. Leve derrame pericárdico. No se observa adenopatías mediastínicas. Algunos linfonodos cervicales inferiores derechos calcificados. Glándula tiroides pequeña y heterogénea. Signos de edema del tejido adiposo subcutáneo de la pared torácica. Sonda enteral avanzada a abdomen. Esqueleto torácico sin lesiones de tipo infiltrativo.
Impresión diagnóstica: Moderado derrame pleural bilateral. Atelectasia casi completa de lóbulos inferiores y de lóbulo medio. Dilatación de la arteria pulmonar. Leve derrame pericárdico.